Informe de TC de tórax
Descripción de hallazgos: Árbol traqueo-bronquial principal permeable. Pulmones sin imágenes de condensación ni nódulos sospechosos. Pequeño nódulo de 2 mm en el lóbulo medio, que impresiona corresponder a impactación mucosa. Superficies pleurales y pericardio sin alteraciones. Corazón de tamaño normal. Grandes vasos mediastínicos de trayecto y calibre normales. No se observa linfonodos mediastínicos aumentados de tamaño. Esqueleto torácico sin lesiones traumáticas ni infiltrativas evidentes. Nódulo tiroideo derecho heterogéneo de 36 mm.
Impresión: Examen sin evidencias de diseminación intratorácica de su enfermedad de base. Nódulo tiroideo derecho.